INFORME DE TC DE TÓRAX

HALLAZGOS:
Árbol tráqueo bronquial principal permeable. No se observa imágenes de condensación. Persisten pequeños nódulos pulmonares en el segmento basal posterior del lóbulo inferior derecho de 3 mm (imagen 160), língula de 3 mm (imagen 155) y segmento basal posterior del lóbulo inferior izquierdo de hasta 3 mm (imágenes de 193 y 220), sin cambios significativos. No han aparecido nuevos nódulos. No se identifica derrame pleural. Corazón de tamaño normal. No se observa derrame pericárdico. Grandes vasos mediastínicos de trayecto y calibre conservado. Placas de ateroma aórticas. Reservorio de quimioterapia en región pectoral izquierda cuyo extremo distal se encuentra en el tronco venoso braquiocefálico izquierdo. Imagen nodular con atenuación de agua, de 17 x 12 mm en el espacio prevascular, en íntimo contacto con el pericardio, presente ya en estudio previo, sin cambios significativos, compatible con un divertículo pericárdico. No se observa linfonodos mediastínicos aumentados de tamaño No se observa lesiones óseas traumáticas ni destructivas en el esqueleto óseo torácico. Pequeña hernia hiatal por deslizamiento.

IMPRESIÓN:
Control de nódulos pulmonares bilaterales estables. Ateromatosis aórtica. Pequeña hernia hiatal.